Tomografía computada de tórax

Hallazgos:
Vía aérea central principal permeable. Estructuras mediastínicas de calibre normal. Escasas placas calcificadas en las paredes aórticas y vasos supraaórticos. No se observa linfonodos mediastínicos aumentados de tamaño. Linfonodo hiliar derecho de aproximadamente 9 mm de diámetro (imagen 81). Nódulo sólido de 2 mm en el lóbulo superior derecho (imagen 59). Nódulo sólido de 4 m de diámetro en el segmento superior del lóbulo inferior izquierdo adosada a la cisura (imagen 85). Corazón de tamaño normal. Pericardio fino. No se observa derrame pleural. No se observa lesiones en el esqueleto torácico . Espondilosis dorsal.

Impresión diagnóstica:
Adenopatía hiliar derecha. Pequeños nódulos pulmonares de naturaleza indeterminada.